Tomografía computada de tórax
Descripción de hallazgos: Adecuada opacificación de la arteria pulmonar y de sus ramas, sin identificarse defectos de llenado. Tronco pulmonar de 23 mm de diámetro. Corazón de tamaño normal, con relación VD/VI conservada. Pericardio fino. Aorta torácica de calibre normal. Tráquea y bronquios principales permeables. Pequeño traqueocele posterolateral derecho no complicado. No se observan focos de condensación pulmonares ni nódulos sospechosos. Superficies pleurales sin alteraciones. No se observan linfonodos aumentados de tamaño. Esqueleto tóracico sin lesiones traumáticas ni destructivas. Lesión hipodensa de 11 mm del segmento VI hepático, de aspecto quístico.
Impresión: Sin evidencia de tromboembolismo pulmonar.